Tomografía computada de tórax

Descripción de hallazgos:
Árbol traqueo-bronquial principal permeable. Bronquiectasias cilíndricas en lóbulos inferiores, língula y lóbulo medio, este último se encuentra disminuido de volumen. Una de estas bronquiectasias en el segmento lateral del lóbulo medio presenta contenido hiperdenso. También hay contenido hipodenso en bronquiectasias del segmento basal lateral del lóbulo inferior derecho. Sin imágenes de condensación. Nódulo pulmonar sólido ubicado en el segmento basal posterior del lóbulo inferior derecho, mide 4 mm (imagen 175) y otro nódulo sólido 3 mm en el segmento apical del lóbulo superior derecho (37). Opacidades en vidrio esmerilado peribroncovasculares en el segmento posterior del lóbulo superior derecho y parcheadas en los segmentos medial del lóbulo medio, lingular y basales de los lóbulos inferiores, mayor a derecha. Defecto diafragmático posterior derecho con contenido adiposo. Superficies pleurales y pericardio sin alteraciones, no se observa derrame. Corazón de tamaño normal. Ateromatosis cálcica coronaria. Grandes vasos mediastínicos de trayecto y calibre normales. Ateromatosis cálcica aórtica. No se observa linfonodos mediastínicos aumentados de tamaño. Esclerosis y acuñamiento anterior de la séptima vértebra dorsal, con preservación del muro posterior vertebral. Dilatación y contenido hiperdenso en el colédoco.

Impresión diagnóstica:
Vidrio esmerilado bilateral, que puede ser de origen inflamatorio. Bronquiectasias bilaterales, con cambios inflamatorios en el lóbulo inferior derecho. Pequeños nódulos pulmonares derechos de naturaleza indeterminada. Atelectasia parcial de aspecto crónico del lóbulo medio. Ateromatosis aórtica y coronaria. Acuñamiento vertebral dorsal medio. Dilatación de la vía biliar extrahepática y posible coledocolitiasis, que se sugiere estudiar dirigidamente.